Hallazgos:
Árbol traqueo-bronquial principal permeable. En mediastino anterior se observa tejido de partes blandas que mide 58 x 14 mm que impresiona corresponder a timo. Pulmones adecuadamente insuflados, sin imágenes de condensación ni nódulos. Superficies pleurales y pericardio sin alteraciones. Corazón de tamaño normal. Grandes vasos mediastínicos de trayecto y calibre normales. Adenopatía supraaórtica de 15 mm e hiliar izquierda de 10 mm. Esqueleto torácico sin lesiones traumáticas ni infiltrativas evidentes.

Impresión diagnóstica:
Hiperplasia del timo. Adenopatía supraaórtica e hiliar izquierda, inespecíficas.